TC de tórax

Hallazgos:
Tráquea y bronquios principales permeables. Grandes vasos mediastínicos de calibre y trayecto normales. Escasas placas calcicas en aorta. No han aparecido imágenes de condensación ni nodulos. Tenues opacidades lineales peribronquiales agrupadas en lóbulo superior derecho y lóbulo medio. Finas bandas atelectasicas basales. Pericardio sin alteraciones. No se observa derrame pleural. Corazón de tamaño normal. No se observan adenopatías mediastínicas. Linfonodos retrocrurales y cervicales inferiores de menor tamaño que en estudio previo. Dudosas Esqueleto torácico sin lesiones infiltrativas evidentes. Cambios degenerativos en la columna dorsal. Nódulos tiroideos hipodensos bilaterales. Reservorio de quimioterapia en región pectoral izquierda con catéter con extremo distal en vena cava superior.

Impresión:
Examen sin hallazgos sugerentes de diseminación torácica. Tenues opacidades peribronquiales en campo pulmonar derecho, probablemente representan bronquiolitis. Ateromatosis calcica aórtica. Nodulos tiroideos.